Tomografía computada de tórax
Hallazgos: Artefacto de movimiento que disminuye la calidad de imagen. Catéter venoso central subclavio derecho con extremo distal en vena cava superior. Árbol traqueobronquial principal permeable. Foco de consolidación compromete casi la totalidad del lóbulo inferior derecho, asociado a un área de vidrio esmerilado, que también compromete el segmento posterior del lóbulo superior derecho y, en menor medida, la periferia del lóbulo medio. Enfisema paraseptal leve de predominio apical. Nódulo calcificado de 5 mm en segmento apicoposterior del lóbulo superior izquierdo, benigno. No se identifica derrame pleural. Pericardio sin alteraciones. Corazón de tamaño normal. Aumento de calibre de arteria pulmonar izquierda de 30 mm. Arteria pulmonar en el tronco mide 23mm. Placas calcificadas en arterias coronarias, aorta y trayecto inicial de vasos supraórticos. No se observan adenopatías mediastínicas Esqueleto torácico sin lesiones de aspecto infiltrativo. Nódulo de Schmorl en relación a platillo inferior de T9. Catéter epicutáneo derecho con extremo en vena cava superior.
Impresión: Foco de condensación del lóbulo inferior derecho. Enfisema pulmonar leve. Ateromatosis aortocoronaria y de vasos supraórticos.